TC de tórax
Descripción de hallazgos: Tráquea y bronquios principales permeables. Catéter venoso yugular derecho con su extremo distal en vena cava superior. Sonda transesofágica avanzada a abdomen. Focos de condensación y en vidrio esmerilado en ambos lóbulos superiores y lóbulos inferiores. En escasas densidades irregulares periféricas de carácter inespecífico No se observan signos de edema pulmonar. No se observa derrame pleural. Grandes vasos mediastínicos de trayecto y calibre normales. Escasas placas calcificadas en las paredes aórticas. No se observa linfonodos mediastínicos mayo evidentes en el eje menor. Pericardio fino. Corazón de tamaño normal. Calcificaciones en arterias coronarias y en el plano valvular aórtico.
Impresión diagnóstica: Condensación pulmonar multifocal probablemente de naturaleza infecciosa. Ateromatosis aórtica y coronaria. Esclerosis calcificada leve del plano valvular aórtico.